TC DE TÓRAX

HALLAZGOS:
Tráquea y bronquios principales permeables. Bronquiectasias cilíndricas bilaterales. Vasos del mediastínico presentan trayecto y calibre conservado. Calcificaciones parietales aorticas. Engrosamiento del intersticio interlobulillar y patrón reticular subpleural bilateral, con predominio en regiones superiores y medias asociado a escasas bronquiolectasias por tracción. No se observa panalización. Nódulos pulmonares sólidos bilaterales de distribución aleatoria, de predominio periférico, el de mayor tamaño mide 7 mm en el segmento basal anterior del lóbulo inferior derecho (imagen 232). No se observa focos de condensación ni derrame pleural. Linfonodos mediastínicos e hiliares de tamaño conservado. Linfonodo paratraqueal derecho calcificado. Corazón de tamaño normal. No se observa derrame pericárdico. Calcificaciones en arterias coronarias. Esqueleto torácico sin lesiones traumáticas ni destructivas.

IMPRESIÓN DIAGNÓSTICA:
Enfermedad pulmonar intersticial, con algunos elementos de fibrosis, con patrón inconsistente con UIP, pudiera ser secundaria a drogas. Bronquiectasias bilaterales. Ateromatosis aortica y coronaria. Pequeños nódulos pulmonares bilaterales de naturaleza indeterminada.